TC de tórax
Descripción de hallazgos: Examen técnicamente adecuado, con buena opacificación de la arteria pulmonar y sus ramas. No se observan defectos de llene en el árbol arterial pulmonar compatibles con trombos. Tronco de la arteria pulmonar de 31 mm de diámetro. Aorta elongada con algunas calcificaciones parietales. Aumento de tamaño del corazón a expensas de las cámaras derechas, con relación VD/VI > 1. Árbol traqueo-bronquial principal permeable. Se identifican dos traqueoceles por el aspecto lateral derecho de la traquea, sin cambios. Atelectasia del LSD, de aspecto cicatricial, con múltiples bronquiectasias quísticas, sin cambios significativos al comparar con estudio anterior. Bronquiectasias y bronquiolectasias por tracción de predominio en los segmentos basales en forma bilateral asociado a áreas de panalización. Persisten imágenes parchadas de condensación peribroncovasculares y periféricas de predominio bi-basal y en el LSI, algunas de ellas a este último nivel algo pseudonodulares de hasta 12 mm (imagen 64), sin cambios. Igualmente se observan áreas de menor de definición de la trama vascular con aparente atrapamiento aéreo que pueden estar en el contexto a zonas de bronquiolitis constrictiva de predominio de lobulos superiores mayor a izquierda. Enfisema paraseptal en el LSI. Las superficies pleurales no demuestran cambios significativos. Derrame pericárdico leve. Adenopatías paratraqueales derechas, subcarinales, en ventana aorto pulmonar, peraesofágicas e hiliares, sin cambios. Reservorio subpectoral derecho, con su extremo distal a nivel de vena cava superior. Esqueleto torácico sin lesiones traumáticas ni infiltrativas evidentes.
Impresión diagnóstica: Estudio sin evidencias de tromboembolismo pulmonar. Signos de hipertensión pulmonar. Enfermedad pulmonar difusa fibrosante y areas de atrapamiento aéreo que impresionan en contexto de bronquilitis constrictiva, sin cambios. Atelectasia cicatricial del LSD con bronquiectasias quísticas. Resto sin variaciones significativas.